TOMOGRAFÍA COMPUTADA DE TÓRAX
HALLAZGOS: Árbol traqueo-bronquial principal permeables. Engrosamiento bronquial para la bronquios de ambos lóbulos inferiores, moderado, presente también en estudio anterior. Ha disminuido los focos de condensación en el lóbulo inferior derecho al comparar con estudio previo. Este lóbulo está disminuido de volumen y se observan opacidades nodulares centrolobulillares, en vidrio esmerilado. El foco de condensación izquierdo persiste sin cambios significativos y se asocia también a disminución de volumen pulmonar. No se observa derrame pleural ni neumotórax. Grandes vasos del mediastino de trayecto y calibre conservado. Ateroesclerosis aórtica y coronaria, sin cambios. Corazón de tamaño normal, pericardio fino. Aumento de tamaño de linfonodos mediastínicos e hiliares bilaterales, sin cambios. Linfonodos cervicales inferiores izquierdos levemente aumentados de tamaño, sin cambios. Fractura de húmero derecho parcialmente visible en este estudio.
IMPRESIÓN: Adenopatías hiliares y mediastínicas, de aspecto reactivo, sin cambios. Regresión parcial de la condensación basal derecha y persistencia de la condensación a izquierda. Su evolución y características sugiere infiltración leucémica.